TC de tórax

Descripción de hallazgos:
Árbol tráqueo-bronquial principal permeable. Engrosamiento bronquial bilateral. Enfisema centrolobulillar y paraseptal. Pulmones sin imágenes de condensación ni nódulos sospechosos. Pequeña cicatriz en el segmento superior del LII. No se observa derrame pleural. Grandes vasos mediastínicos de trayecto y calibre normal. Placas de ateroma calcificadas en arco aórtico y arterias coronarias. No se observa linfonodos mediastínicos aumentados de tamaño. Corazón de tamaño normal. Hernia de Bochdalek derecha con contenido adiposo. Adenoma suprarrenal izquierdo de 22 mm. Esqueleto torácico sin alteraciones.

Impresión diagnóstica:
Enfisema pulmonar. Ateromatosis cálcica de arco aórtico y arterias coronarias.